Tomografía computada de tórax
Descripción de hallazgos: Tráquea y bronquios principales permeables, de calibre y trayecto normal. Parénquima pulmonar y estructura normal, sin focos de condensación ni nódulos sospechosos. Pequeños granulomas calcificados en la base derecha. Pleura y pericardio sin alteraciones. Corazón de tamaño normal. Grandes vasos mediastínicos de calibre y trayecto conservado. Placas parietales calcificadas en aorta ascendente. Arco aórtico y aorta ascendente y ramas supraaórticas. Linfonodos mediastínicos e hiliares de características normales. Esqueleto óseo no presenta lesiones traumáticas ni infiltrativas evidentes. Nódulo tiroideo izquierdo de 9 mm.
Impresión: Examen sin hallazgos sugerentes de diseminación de su enfermedad del tórax. Ateromatosis aórtica.